Informe de TC de tórax
Hallazgos: Árbol traqueo-bronquial principal permeable. Pulmones sin imágenes de condensación. La opacidad triangular adyacente a la banda atelectásica del segmento basal anteromedial del LII (imagen 237) no presenta sin variaciones. Superficies pleurales y pericárdica sin alteraciones. Corazón de tamaño normal. Grandes vasos mediastínicos de calibre y trayecto normales. Ateromatosis calcificada en el arco aórtico. No se observa linfonodos mediastínicos aumentados de tamaño. Esqueleto torácico sin lesiones destructivas ni infiltrativas evidentes. Reservorio de quimioterapia pectoral derecho, con catéter cuyo extremo distal se ubica en vena cava superior. Signos de esófago - entero anastomosis, sin masas adyacentes.
Impresión: Examen sin cambios respecto a estudios previos.